Informe de TC de tórax

Hallazgos:
Árbol tráqueo-bronquial principal permeable. No se observan focos de condensación. En el segmento apical del lóbulo inferior derecho se observa un pequeño nódulo de 5 mm (imagen 169). No se observan otros nódulos pulmonares. Superficie pleural sin alteraciones evidentes. Corazón de tamaño normal. No se observa derrame pericárdico. Grandes vasos mediastínicos de calibre y trayecto normales. No se observan linfonodos mediastínicos aumentados de tamaño. En el mediastino anterior se identifica tejido heterogéneo de densidad grasa que puede corresponder a resto de tejido tímico. Esqueleto torácico sin lesiones óseas traumáticas ni infiltrativas.

Impresión:
Nódulo pulmonar derecho inespecífico. Restos de tejido tímico en mediastino anterior.